INFORME DE TC DE TÓRAX

HALLAZGOS:
Vía aérea principal permeable. No se observa focos de condensación ni nódulos pulmonares sospechosos. Pequeños nódulos pulmonares bilaterales menores de 3 mm que impresionan corresponder a impactaciones mucosas de la vía aérea periférica. No se observa derrame pleural. Grandes vasos mediastínicos permeables y de calibre normal. Calcificaciones parietales aórticas y vasos supraaórticos. Corazón de tamaño conservado. Calcificaciones en el plano valvular aórtico. Linfonodos mediastínicos de tamaño normal. No se observa adenopatías hiliares ni axilares. Pequeños nódulos hipodensos tiroideos bilaterales, mayor en el istmo de 11 mm. Múltiples lesiones escleróticas de distribución difusa en el esqueleto torácico, algunas de discreto mayor tamaño que en examen previo.

IMPRESIÓN:
Compromiso óseo esclerótico difuso de aspecto secundario. Ateromatosis aórtica y de troncos supraaórticos. Pequeños nódulos tiroideos.